TC de tórax
Descripción de hallazgos: Se obtiene adecuada concentración de contraste en arteria pulmonar y aorta. Aorta de calibre y trayecto conservados. Arteria pulmonar y sus ramas principales permeables. No se observa defectos de llene endoluminal sugerentes de trombos. Corazón de tamaño normal. Relación VD/VI < 1. Vasos mediastínicos de trayecto y calibre normales. Tráquea y bronquios principales permeables. No se observan nódulos pulmonares ni focos de condensación evidentes. No se observan linfonodos mediastinicos aumentados de tamaño. Aorta abdominal, iliacas comunes, internas y externas, de calibre conservado, sin placas en su pared. Tronco celíaco, arterias mesentérica superior e inferior permeables, de trayecto y calibre normales. Arterias renales son únicas, y se contrastan sin dificultad durante la fase angiográfica. Los riñones concentran y excretan el medio de contraste en forma precoz y simétrica. Vena cava de trayecto y calibre normales. Vesícula biliar con imagen de densidad calcica en su interior.
Impresión: AngioTC de Tórax y abdomen sin hallazgos de significado patológico. Colelitiasis.